TC de tórax
Hallazgos: Árbol tráqueo-bronquial principal permeable. Persisten las opacidades en vidrio esmerilado bilateral que presentan un predominio peribroncovascular más evidente en este examen. Han aparecido algunas áreas de opacidades en vidrio esmerilado en lóbulo superior izquierdo. En los regiones apicales se visualizan nódulos centrolobulillares que no eran tan evidentes en estudio previo. Bandas atelectásicas en lóbulos superiores y segmentos basales de los lóbulos inferiores sin cambios. Engrosamiento del intersticio peribroncovascular y algunos septos periféricos en lóbulo superior derecho. Grandes vasos mediastínicos de trayecto y calibre normal. Tronco de la arteria pulmonar mide 22 mm. No se observa derrame pleural. Linfonodos mediastínicos aumentados de tamaño, ninguno mayor a 10 mm. Corazón de tamaño normal. Esteatosis hepática.
Impresión: Persistencia de las opacidades en vidrio esmerilado bilateral y bandas atelectásicas sospechosas de neumonia organizada que impresionan en el contexto de su enfermedad de base. Los nódulos apicales centrolobulillares pueden eventualmente corresponder al compromiso descrito o ser parte del cuadro infeccioso viral.